Antecedentes clínicos: Neoplasia de colon con metástasis pulmonares y hepáticas.
Hallazgos: Los nódulos pulmonares no presentan cambios significativos de tamaño, han disminuido discretamente no más de 1 mm. Algunos de ellos con sus contornos menos definidos que en estudio anterior. No han aparecido otros nódulos o focos de condensación. Superficies pleurales normales. Corazón y grandes vasos sin variaciones. No se identifican adenopatías mediastínicas o hiliares. Vía venosa en vena cava superior. Estructura ósea sin lesiones.
Impresión: Nódulos pulmonares con discreto menor diámetro que en estudio anterior.